Hallazgos:
Vía aérea principal permeable. Engrosamiento difuso de las paredes bronquiales. Enfisema paraseptal y sustancia de predominio superior. No se observa focos de condensación. Pequeño opacidad nodular de 4 mm en el segmento apical del lóbulo superior derecho (imagen 62). No se observa nódulos de carácter sospechoso. No se observa derrame pleural. Grandes vasos mediastínicos permeables. Placas de ateroma parcialmente calcificadas en la aorta y origen de los troncos supraaórticos. Corazón de tamaño normal. No se observa derrame pericárdico. Aumento de tamaño difuso de la glándula tiroides. No se observa adenopatías hiliares ni mediastínicas. Pequeña hernia hiatal por deslizamiento. Acuñamiento anterior del cuerpo vertebral T6.

Impresión:
Sin evidencias de diseminación secundaria. Enfisema pulmonar. Ateromatosis aórtica. Hernia hiatal. Bocio difuso. Acuñamiento de cuerpo vertebral dorsal medio.